TOMOGRAFÍA COMPUTADA DE TÓRAX
HALLAZGOS: Árbol traqueo-bronquial principal permeable. Bronquiolectasias aisladas de los lóbulos superiores. Pulmones adecuadamente insuflados, sin imágenes de condensación. Pequeños nódulos de 4 mm en segmento basal lateral del LID (Imagen 183 y 188) y en el segmento apical de lóbulo superior derecho (imagen 55), sin cambios. Algunos nódulos alargados, con aspecto de linfonodos intrapulmonares en la cisura menor. Leve enfisema pulmonar de predominio centrolobulillar. Quiste pulmonar de 10 mm en segmento posterior del lóbulo inferior izquierdo. Sin evidencias de derrame pleural. Corazón de tamaño normal. No se observa derrame pericárdico. Grandes vasos mediastínicos permeables. No se observa linfonodos mediastínicos aumentados de tamaño. Esqueleto torácico sin evidencia de lesiones traumáticas ni destructivas. Nódulo mamario derecho, de bordes espiculados, de aproximadamente 20 mm en su eje mayor, retroareolar. Algunos linfonodos axilares de hasta 7 mm. Tiroides aumentada de tamaño, particularmente el lóbulo derecho, con algunos nódulos hipodensos de hasta 10 mm. Reservorio de quimioterapia en región pectoral anterior izquierda, conectado a catéter subclavio izquierdo, con extremo distal en vena innominada.
IMPRESIÓN: Pequeños nódulos pulmonares derechos de naturaleza indeterminada, estables. Leve enfisema pulmonar. Nódulo mamario derecho de aspecto neoplásico. Bocio nodular.